TC de tórax

Hallazgos:
Árbol traqueo-bronquial principal permeable. Focos de relleno alveolar nodulares marginados por vidrio esmerilado en el segmento anterior del LSI, segmento medial del LM, segmento basal anterior derecho y segmento apical del LSD. Nódulo sólido subpleural en el segmento superior del LID de 8 mm. Leve engrosamiento del intersticio axial. Atelectasias subsegmentarias basales izquierdas. Leve derrame pleural izquierdo, con atelectasia pasiva del parénquima pulmonar subyacente. Superficies pleurales y pericardio sin alteraciones. Corazón de tamaño normal. Ateromatosis coronaria. Dilatación del tronco de la arteria pulmonar, mide 40 mm. Restantes grandes vasos mediastínicos calibre normal. No se observan linfonodos mediastínicos aumentados de tamaño. Esqueleto torácico sin lesiones traumáticas ni infiltrativas evidentes.

Impresión:
Condensación multifocal de aspecto nodular con halo en vidrio esmerilado, de probable origen inflamatorio-infeccioso. Considerar la posibilidad de Aspergillosis invasiva Signos de edema intersticial. Leve derrame pleural izquierdo. Signos de hipertensión pulmonar. Ateromatosis coronaria.